TC de tórax

Antecedentes clínicos:
Ca adenoideo quístico del paladar. Seguimiento. Se dispone de estudio previo.

Hallazgos:
Árbol traqueobronquial principal permeable. Pulmones sin imágenes de condensación. Nódulos de 3 mm en el segmento anterior de lóbulo superior derecho (imagen 162) y en el segmento apicoposterior del lóbulo superior izquierdo (imagen 69). Pequeños nódulos centrolobulillares agrupados en el segmento anterior del lóbulo superior izquierdo (imagen 121). Imágenes de enfisema paraseptal en el lóbulo superior derecho. Sutura y bandas de retracción de aspecto residual en el lóbulo superior derecho. No se observa derrame pleural. Corazón de tamaño normal. Pericardio sin alteraciones. Grandes vasos mediastinicos de calibre y trayecto normales. No se observa linfonodos mediastinicos aumentados de tamaño. Esqueleto torácico sin lesiones traumáticas ni infiltrativas evidentes. Pequeña hernia hiatal por deslizamiento. Pequeña hernia diafragmática posterior izquierda con contenido adiposo.

Impresión:
Pequeños nódulos pulmonares bilaterales de naturaleza indeterminada. Leve enfisema paraseptal y cambios de aspecto cicatricial en el lóbulo superior derecho. Pequeña hernia hiatal.